Informe de TC de tórax

Hallazgos:
Cambios actínicos en el pulmón derecho sin variaciones. Nódulos pulmonares bilaterales estables. No han aparecido otros nódulos pulmonares. No se observan focos de condensación. Superficies pleurales normales, sin derrame. Grandes vasos de trayecto y calibre conservado. Arterioesclerosis aórtica. Corazón de tamaño normal. Pericardio sin alteraciones. No se observan lesiones óseas.

Impresión:
Nódulos pulmonares estables. Hernia hiatal. Arterioesclerosis coronaria.